Tomografía computada de tórax
Hallazgos: Arbol traqueobronquial principal permeable. No hay focos de condensación ni nódulos pulmonares mayores a 3 mm. Han regresado las imágenes en vidrio esmerilado en el pulmón derecho. Persiste un patrón intersticial basal posterior bilateral sin cambios significativos al comparar con estudio previo. No se observa derrame pleural ni pericárdico. Superficies pleurales y pericárdicas sin alteraciones. Grandes vasos del mediastino de calibre y trayecto normal. Aorta ascendente mide 37 mm, aorta descendente 27 mm y tronco de la arteria pulmonar 27 mm. Presenta calcificaciones parietales en cayado de la aorta y aorta descendente. Catéter de reservorio de quimioterapia de vena yugular derecha con extremo distal en vena cava superior No se observa linfonodos mediastínicos aumentados de tamaño. Esqueleto torácico sin lesiones.
Impresión diagnóstica: Examen sin evidencias de diseminación intratorácica. Signos de enfermedad intersticial sin cambios al comparar con estudio anterior. Ateroesclerosis aórtica.